HALLAZGOS: Tráquea y bronquios principales permeables. Pulmones adecuadamente insuflados. No se observan focos de condensación. El nódulo solido del lóbulo superior derecho (imagen 49), ha disminuido significativamente de tamaño, mide 4,5 x 3,5 mm (media 6,5 x 5,5 mm). Pequeños nódulos calcificados de aspecto benigno. Pleura y pericardio de aspecto normal. Corazón de tamaño normal. Grandes vasos mediastínicos de calibre y trayecto normal. Placas de ateroma calcificadas en aorta. No se observa linfonodos mediastínicos aumentados de tamaño
IMPRESIÓN: Disminución de tamaño del nódulo pulmonar del lóbulo superior derecho. Ateromatosis aórtica.